Informe de TC de tórax
Descripción de hallazgos: Árbol tráqueo-bronquial principal permeable. Impactaciones mucosas en vía aérea distal. Persisten numerosos nódulos pulmonares bilaterales, algunos han aumentado de tamaño respecto de examen previo, por ejemplo, el nódulo del lóbulo inferior izquierdo aumento de 15 a 19 mm de diámetro (imagen 112), otro del segmento superior del lóbulo inferior derecho aumentó de 17 a 24 mm (imagen 76) y un nódulo de 13 a 17 mm en el mismo lóbulo (imagen 107), contactando la pleura. Leve enfisema pulmonar de predominio paraseptal. Ha aparecido derrame pleural leve y atelectasias basales derechas. Corazón de tamaño normal, con pericardio fino. Grandes vasos mediastínicos de trayecto y calibre normal. Se observa dilatación e imagen hipodensa central que compromete desde la arteria pulmonar derecha hacia las arterias lobar superior y del lóbulo medio, con extensión ramas segmentarias. Otras imágenes similares que comprometen el lumen de la arterias segmentaria basales lateral y anterior del lóbulo inferior derecho, anterior del lóbulo superior izquierdo y ramas subsegmentarias basales posteriores bilaterales. Calcificaciones parietales aórticas y en arterias coronarias. No se observa linfonodos mediastínicos aumentados de tamaño. Esqueleto torácico sin lesiones óseas traumáticas o destructivas evidentes.
Impresión: Imagen compatible con tromboembolismo pulmonar aspecto agudo bilateral sin signos de sobrecarga ventricular. Nódulos pulmonares bilaterales compatibles con metástasis de mayor tamaño que en examen previo. Derrame pleural leve derecho de reciente aparición. Enfisema pulmonar leve. Ateromatosis aórtica y coronaria.